Informe de TC de tórax
Descripción de hallazgos: Árbol tráqueo-bronquial principal permeable. Aumento considerable del calibre de arteria pulmonar, midiendo 3.4 cm de diámetro Se observa imagen sugerente del defecto del tabique interauricular con paso de medio de contraste desde aurícula derecha hacia aurícula izquierda. Cámaras cardíacas derechas aumentadas de tamaño. No se observan imágenes sugerentes de TEP Pulmones bien insuflados, sin sombras de condensación ni nódulos. En ambos pulmones se observan nódulos centrolobulillares mal definidos especialmente en lobulos superiores, que pudieran estar en el contexto de su hipertensión pulmonar. No se observa derrame pleural ni neumotórax No se observa linfonodos mediastínicos aumentados de tamaño.
Impresión diagnóstica: Examen negativo para TEP. Signos de Hipertensión Pulmonar. CIA con aparente inversión del flujo (Sd de Eisenmenger)